Hallazgos:
Se obtuvo moderado opacidad del territorio arterial pulmonar con inyección de contraste demostrando tronco de la arteria pulmonar de calibre normal, y permeabilidad de las ramas principales e intrapulmonares, la evaluación se vio limitada por la presencia de artefacto de movimiento respiratorio. La tráquea subglótica presenta una estenosis significativa, con deformación del lumen, el cual alcanza un calibre de 6 mm., en este punto existe aumento de volumen de partes blandas especialmente en la región pre-traqueal, que mide aproximadamente 2.5 cm. y hace cuerpo con la glándula tiroides la cual se observa de límites mal definidos. Hacia distal la tráquea es de calibre normal al igual que ambos bronquios principales. En cuanto al parénquima pulmonar existe focos de relleno alveolar periféricos en la língula, y atelectasias planas en ambos lóbulos inferiores. Aumento de la densidad en vidrio esmerilado en ambos lóbulos superiores, que no estaba presente en el estudio previo. Ya no es visible derrame pleural bilateral. Persiste elevación significativa del hemidiafragma derecho. Corazón de tamaño normal, calcificaciones en arterias coronales.

Impresión:
Estenosis de la tráquea subglótica, aumento de volumen de partes blandas que hace cuerpo con la tiroides, plantea el diagnóstico diferencial entre una lesión infiltrativa v/s hematoma glándula en evolución, eventualmente complementar con ultrasonido o tomografía computada contrastada de cuello. Foco periférico de consolidación lingular y aumento de la densidad en vidrio esmerilado de lóbulos superiores, que puede representar proceso infeccioso ¿germen oportunista?. Atelectasia basal derecha en relación a elevación significativa del hemidiafragma derecho.